TOMOGRAFÍA COMPUTADA DE TÓRAX
HALLAZGOS: Válvula aórtica bicúspide, con rafe calcificado entre los velos coronario derecho e izquierdo, presenta calcificación y engrosamiento severo de número con apertura limitada. Medidas de la aorta (en mm): Segmento Medida Anillo valvular aórtico 29 Porción sinusal 36 x 37 x 38 Unión sino-tubular 33 x 29 Aorta ascendente diámetro máximo 45 x 46 Arco aórtico transverso 25 Arco aórtico distal 25 Istmo 25 Aorta descendente 29 No se observa flap de disección, hematoma intramural ni cambios inflamatorios periaórticos. Orígenes de arterias coronarias y troncos supraaórticos permeables Tronco de arteria pulmonar mide 30 mm Corazón aumentado de tamaño, hipertrofia concéntrica del VI y dilatación de aurícula izquierda. Vía aérea central permeable. Pulmones poco insuflados, opacidad de aspecto atelectásico en ambas bases. Como variante se observa un lóbulo de la ácigos. Trazas de enfisema. No hay contacto directo de la tabla interna del esternón con estructuras cardíacas o vasculares mayores. No hay calcificación de la aorta ascendente.
IMPRESIÓN: Esclerosis cálcica avanzada de válvula aórtica bicúspide. Dilatación de la aorta ascendente con diámetro máximo 45 mm.